Descripción de hallazgos:
Vía aérea principal permeable. No se observa focos de condensación ni nódulos pulmonares sospechosos. No se identifica derrame pleural. Grandes vasos mediastínicos de calibre normal. Calcificaciones parietales aórticas y en el origen de los troncos supraaórticos. No se observa compromiso cálcico de la aorta ascendente ni de las arterias subclavias en sus porciones valorables. Corazón de tamaño normal. Calcificaciones coronarias. No se observa derrame pericárdico. Linfonodos mediastínicos de tamaño normal. Disminución difusa de la densidad hepática. Esqueleto torácico sin lesiones destructivas.

Impresión:
Ateromatosis aortocoronaria. Esteatosis hepática difusa.